TOMOGRAFÍA COMPUTADA DE TÓRAX
HALLAZGOS: Vía aérea principal permeable. Cambios postquirúrgicos compatibles con lobectomía media y material de sutura en el lóbulo superior derecho. Opacidad nodular sólida peribroncovascular con broncograma aéreo y pequeñas calcificaciones en el segmento basal anteromedial del lóbulo inferior izquierdo, que ha permanecido estable, mide aproximadamente 15 mm. Foco de enfisema paraseptal en el segmento basal anteromedial del lóbulo inferior izquierdo. No se observa derrame pleural. Corazón de tamaño normal. No se observa derrame pericárdico. Grandes vasos mediastínicos trayecto y calibre normal. No se observa linfonodos aumentados de tamaño. Reservorio de quimioterapia en plano subcutáneo de la región pectoral derecha con extremo distal en vena cava superior. Esqueleto torácico sin lesiones traumáticas ni destructivas.
IMPRESIÓN: Opacidad nodular del lóbulo inferior izquierdo, que no presenta cambios respecto a estudio previo.